Informe de TC de tórax

Hallazgos:
Examen técnicamente limitado por artefacto de movimiento, el que es más evidente en las bases pulmonares. Se logra adecuado contraste a nivel de arteria pulmonar, con limitación de la evaluación de las ramas de los segmentos basales de los lóbulos inferiores. Bajo estas condiciones no se observan defectos de llene sugerentes de trombos. Arteria pulmonar a nivel de la bifurcación de calibre normal. Cámaras cardiacas de tamaño normal, sin desviación de septo y con relación VD/VI menor a 1. Árbol tráqueo-bronquial principal permeable. Grandes vasos mediastínicos de calibre normal. Origen común de ambas arterias carótidas. Ateromatosis cálcica del arco aórtico y de la aorta descendente.. Pulmones bien insuflados, sin imágenes de condensación. Bandas atelectásicas en ambas bases pulmonares. Imagen quística aérea de 15mm en el segmento anteromedial del lóbulo inferior izquierdo. No se observa derrame pleural. No se observa linfonodos mediastínicos aumentados de tamaño.

Impresión diagnóstica:
Examen técnicamente limitado, en estas condiciones, no se observa tromboembolismo pulmonar. Bandas atelectásicas bibasales.